TC de tórax
Hallazgos: Árbol tráqueo-bronquial principal permeable. Grandes vasos mediastínicos de trayecto y calibre normal. Pulmones bien insuflados, sin imágenes de condensación. Nódulo sólido de 2 mm en el segmento apical del LSD. Nódulo poligonal de 3 mm en el segmento anterior del LSD. No se observa derrame pleural. No se observa linfonodos mediastínicos aumentados de tamaño. Corazón de tamaño normal.
Impresión: Nódulos sólido en el segmento apical del LSD, indeterminado Nódulos sólido en el segmento anterior del LSD, benigno